Informe de TC de tórax

Hallazgos:
Árbol traqueo-bronquial principal permeable. Leve engrosamiento bronquial perihiliar con algunas imágenes de impactación mucosa. Pulmones adecuadamente insuflados, sin imágenes de condensación. Nódulos pulmonares bilaterales sin cambios significativos respecto a estudio previo. No han aparecido otros nódulos pulmonares. Algunas imágenes de enfisema centrolobulillar en el LM y LID. Superficies pleurales y pericardio sin alteraciones. Corazón de tamaño normal. Grandes vasos mediastínicos de trayecto y calibre normales. El tronco de la arteria pulmonar mide 26 mm. No se observan linfonodos mediastínicos aumentados de tamaño. Esqueleto torácico sin lesiones traumáticas ni infiltrativas evidentes.

Impresión:
Control de nódulos pulmonares bilaterales, sin cambios significativos. Leve enfisema centrolobulillar, sin variación respecto a estudio previo.